Informe de TC de tórax

Descripción de hallazgos:
Árbol traqueo-bronquial principal permeable. No se identifica focos de condensación. Nódulo subsólido pulmonar en el segmento lateral de lóbulo medio (imagen 187) sin cambios con respecto al estudio previo. Múltiples nódulos sub-sólidos pulmonares en el LSD, LM y lóbulos superior e inferior izquierdos sin cambios significativos. El mayor de ellos de canal lóbulo superior derecho, mide 7 mm (imagen 68). No han aparecido nuevos nódulos. No se observa derrame pleural ni neumotórax. Superficies pleurales y pericardio sin alteraciones. Corazón de tamaño normal. Grandes vasos mediastínicos de trayecto y calibre normales. Arteria subclavia derecha aberrante como variante anatómica. No se observan linfonodos mediastínicos aumentados de tamaño. Pequeñas imágenes óseas líticas de contornos bien delimitados, más evidentes en cuerpos vertebrales, sin cambios.

Impresión diagnóstica:
Nódulos pulmonares bilaterales sin cambios.